Informe de TC de tórax
Hallazgos: Tráquea y bronquios principales permeables y de calibre conservado. No se observan focos de condensación. Banda lineal de aspecto cicatricial en el lingula. No se observa derrame pleural. Grandes vasos mediastínicos de trayecto y calibre normal. Corazón de tamaño normal. No se observan linfonodos hiliares o mediastínicos aumentados de tamaño. Linfonodo retrocrural de 7 mm que ha aumentado de tamaño al comparar con estudio del Septiembre del 2011. Catéter de quimioterapia con extremo en vena cava superior. Posible nódulo tiroideo izquierdo de 16 mm que se sugiere evaluar con ecotomografia si se estima necesario.
Impresión: Adenopatía retrocrural.